TC de tórax

Hallazgos:
Examen técnicamente adecuado, con buena opacificación de la arteria pulmonar y sus ramas. No se observan defectos de llene en el árbol arterial pulmonar compatibles con trombos. Tronco de la arteria pulmonar de 23 mm de diámetro. Cámaras cardiacas de tamaño conservado, con relación VD/VI < 1. Extenso compromiso ateromatoso de la aorta y vasos supraaórticos. Son de calibre y trayecto conservado. Adenopatías mediastínicas de hasta 10 mm en su eje menor. No se observa derrame pleural. Pericardio sin alteraciones. Focos de condensación bilaterales, en el segmento apicoposterior de lóbulo superior izquierdo y en ambos lóbulos inferiores, asociado a la presencia de nódulos centrolobulillares de predominio en los lóbulos superiores, algunos de ellos con configuración en "árbol en brote", hallazgos que muy posiblemente están en contexto inflamatorio-infeccioso. El foco de condensación del lóbulo inferior izquierdo se asocia a atelectasia parcial de éste. Cambios degenerativos de la columna dorsal.

Impresión:
Examen sin evidencias de tromboembolismo pulmonar. Focos de condensación bilaterales asociado a nódulos centrolobulillares y atelectasia parcial del lóbulo inferior izquierdo, hallazgos que posiblemente están en contexto inflamatorio - Infeccioso. Extenso compromiso ateromatoso aórtico y supraaórticos.